Informe de TC de tórax
Hallazgos: Leve neumotórax izquierdo. Tráquea y bronquios principales permeables. Condensación en segmentos posteriores de ambos lóbulos inferiores, asociado a vidrio esmerilado y tenue reticulación intralobulillar. Vidrio esmerilado difuso en LSI. Grandes vasos mediastínicos permeables, de calibre normal. Como variante anatómica se observa vena pulmonar con tres ramas derechas. Mínimo derrame pleural izquierdo. No se observa derrame pericárdico. No se observa linfonodos mediastínicos aumentados de tamaño. Corazón de tamaño normal. Bazo de tamaño normal. Presenta dos lesiones hipovasculares, la mayor de 42 mm en el polo superior, que impresionan corresponder a infartos.
Impresión: Lesiones hipovasculares esplénicas sugerentes de infartos. Leve hidroneumotorax izquierdo. Focos de condensación en ambos lóbulos inferiores. Densidad en vidrio esmerilado en LSI, inespecífico.